Hallazgos: Árbol traqueo-bronquial principal permeable. Pulmones adecuadamente insuflados, sin imágenes de condensación. Opacidad nodular de 6 mm en segmento basal lateral de lóbulo inferior derecho sin variaciones de forma ni de tamaño (imagen 246). No han aparecido otros nódulos. No se observa derrame pleural ni pericárdico. Corazón de tamaño normal. Grandes vasos mediastínicos de calibre y trayecto normal. Ateromatosis aórtica y coronaria. No se observa linfonodos mediastínicos aumentados de tamaño. No se observa lesiones óseas traumáticas ni destructivas. Reservorio en pared torácica izquierda con catéter con extremo distal en vena innominada.
Impresión diagnóstica: Opacidad nodular del lóbulo inferior derecho, sin variación respecto a estudio previo. Ateromatosis aorto-coronaria.